Hallazgos: Árbol traqueo bronquial principal permeable, con secreciones espumosas braquiales. Cánula endotraqueal con extremo distal a 5.l2 cm de la carina. Se ha instalado catéter multipropósito en cavidad pleural basal derecha, con la que se ha drenado casi completamente el derrame pleural ipsilateral, logrando una expansión parcial del lóbulo inferior. Persiste atelectasia subsegmentaria en el segmento medial del lóbulo medio. El derrame pleural izquierdo y la atelectasia pasiva completa del lóbulo inferior izquierdo no presentan cambios respecto a estudio previo. Persiste atelectasia subsegmentaria de la lingula. Corazón aumentado de tamaño. Mínimo derrame pericárdico. Grandes vasos mediastínicos son de trayecto y calibre conservado. Catéter venoso central subclavio derecho, con extremo distal en la aurícula derecha. Esqueleto torácico sin alteraciones. Sonda enteral con extremo distal en estómago. Nódulo suprarrenal derecho, de 20 mm y 24 UH.
Impresión diagnóstica: Drenaje casi completo del derrame pleural derecho, vía catéter pleural multipropósito, con reexpansión parcial del lóbulo inferior ipsilateral. Derrame pleural izquierdo y atelectasia pasiva del lóbulo inferior, sin cambios. Mínimo derrame pericárdico. Nódulo suprarrenal derecho de naturaleza indeterminada. Se sugiere estudio dirigido.